TC de tórax
Hallazgos: Árbol tráqueo bronquial principal permeable. No se observa foco de condensación. Nódulos pulmonares con densidad de partes blandas, tres a derecha y cuatro a izquierda, el de mayor tamaño ubicado en el segmento lateral del lóbulo medio (imagen 167) de 7 mm. Otros nódulos calcificados en el segmento superior del lóbulo inferior derecho, benignos. Superficies pleurales y pericárdicas sin alteraciones. Grandes vasos mediastínicos de trayecto y calibre conservado. Calcificaciones aortocoronarias. Corazón de tamaño normal. No se observa linfonodos mediastínicos mayores de 10 mm de diámetro menor. No se observa lesiones traumáticas ni destructivas evidentes.
Impresión: Nódulos pulmonares bilaterales, de naturaleza indeterminada. Ateromatosis calcificada aortocoronaria.